Hallazgos:
Tráquea y bronquios principales visibles se encuentran permeables. Mucosidad en tráquea. No se observa foco de condensación pulmonar. En segmento anterior del LSI y porción medial del segmento anterior del LSD se observan opacidades lineares irregulares que impresionan retraer algunos bronquiolos y generar distorsión en la arquitectura pulmonar y opacidades en vidrio esmerilado sobreagregado. Nódulo pulmonar de 3mm en segmento apical del LSD (Imagen 62) y otro de 3mm en segmento basal lateral del LII (Imagen 153). Enfisema centrolobulillar mayor en lóbulos superiores. Ascenso diafragmatico izquierdo. Leve engrosamiento pleural en relación a las alteraciones descritas previamente en lóbulos superiores, Derrame pleural marginal izquierdo. Pericardio fino. Grandes vasos mediastínicos de calibre normal. Como variante anatómica se observa origen común del tronco braquiocefálico derecho y la arteria carótida izquierda desde el arco aórtico. Aparente stent coronario derecho. Corazón de tamaño normal. Ateromatosis coronaria calcificadas. No se observan linfonodos aumentados de tamaño. No se observan nódulos sospechosos de recidiva en el mediastino. No se observa lesiones oseas infiltrativas ni traumáticas evidentes. Cambios degenerativos en columna dorsal.

Impresión:
Cambios cicatriciales-residuales en ambos porciones mediales de los lóbulos superiores de aspecto post-actinico. Derrame pleural marginal izquierdo. Enfisema pulmonar. Pequeños nódulos pulmonares bilaterales, inespecíficos. Ascenso diafragmático izquierdo, posiblemente secundario a parálisis frénica. Ateromatosis aortica y coronaria.